TC de tórax

Hallazgos:
Árbol tráqueo-bronquial principal permeable. Estructuras vasculares mediastínicas sin alteraciones, salvo una variante anatómica (arteria subclavia derecha aberrante). Nodulo pulmonar de 3,8 mm en el segmento anterior del lóbulo superior izquierdo, sin variaciones. Nódulo de 3 mm en el plano de la cisura pleural mayor a izquierda, sin variaciones. Nódulo de 3,5 mm en el segmento basal anteromedial del lobulo inferior izquierdo, sin variaciones. No se observa linfonodos mediastínicos aumentados de tamaño. Corazón de tamaño normal. Vesícula biliar de pared engrosada y con cálculos en su interior.

Impresión:
Pequeños nódulos pulmonares de naturaleza indeterminada, estables en tamaño. Arteria subclavia derecha aberrante. Colelitiasis. Pared vesicular engrosada.